Informe de TC de tórax
Hallazgos: En fase vascular pulmonar se observa un trombo que cabalga sobre la bifurcación de la arteria para el lóbulo inferior derecho. En el resto del territorio vascular no se observan defecto de llene. El tronco de la arteria pulmonar principal mide 26 mm. Corazón de tamaño normal. La relación VD - VI es menor de 1. Linfonodos mediastínicos normales. Tráquea y bronquios permeables, de calibre conservado. Parénquima pulmonar de estructura normal sin focos de condensación ni nódulos mayores de 3mm.
Impresión diagnóstica: Hallazgos compatibles con trombo embolismo pulmonar segmentario basal derecho, sin signos de sobre carga ventricular.